Informe de TC de tórax

Descripción de hallazgos:
En el territorio pulmonar no se observan defectos de llene que sugieran tromboembolismo. El tronco de la arteria pulmonar principal mide 25 mm. Corazón de tamaño normal. La relación ventrículo derecho - ventrículo izquierdo es menor de 1. Tráquea y bronquios permeables, de calibre conservado. Leve engrosamiento bronquial bilateral. No se observan focos de condensación ni nódulos sospechosos. Superficies pleurales normales. Aorta torácica de calibre conservado con cambios ateromatosos. Esteatosis hepática como hallazgo incidental.

Impresión diagnóstica:
Examen negativo para tromboembolismo pulmonar.